TC DE TÓRAX
DESCRIPCIÓN DE HALLAZGOS: Árbol traqueo-bronquial principal permeable. Persisten condensación y atelectasia parcial del LM, língula y segmentos basales del LII, sin cambios. Nódulo calcificado de 3 mm basal izquierdo, benigno. Derrame pleural laminar bibasal. Superficies pleurales y pericardio sin alteraciones. Corazón de tamaño normal. Derrame pericárdico laminar sin cambios. Grandes vasos mediastínicos de trayecto y calibre normales. No se observan linfonodos mediastínicos aumentados de tamaño. Esqueleto torácico sin lesiones. Tejido tímico en mediastino anterior, posiblemente por hiperplasia.
IMPRESIÓN DIAGNÓSTICA: Examen sin cambios significativos.